DESCRIPCIÓN DE HALLAZGOS:
Àrbol tráqueo bronquial principal permeable. No se observa imágenes de condensación. Nódulo de 3 mm en el segmento apical del lóbulo superior derecho (imagen 67). Finas bandas atelectásicas bibasales. Superficies pleurales y pericardio sin alteraciones. Corazón de tamaño normal. Grandes vasos mediastínicos permeables, de trayecto y calibre normales. Tronco de la arteria pulmonar de 24 mm de diámetro. No se observa defectos de llene en el árbol arterial pulmonar sugerentes de tromboembolismo pulmonar. No se observa linfonodos mediastínicos de tamaño aumentado. Esqueleto torácico sin lesiones destructivas evidentes. Marcada espondilosis dorsal. Pequeña hernia hiatal.

IMPRESIÓN DIAGNÓSTICA:
Nódulo de 3 mm superior derecho de naturaleza indeterminada.